INFORME DE TC DE TÓRAX

HALLAZGOS:
Tráquea y bronquios fuentes permeables. Con epicentro en el lóbulo medio, se observa una gran masa pulmonar heterogénea, predominantemente sólida, de contornos lobulados y bordes espiculados, que mide aproximadamente 55 x 42 mm en sus diámetros máximos (previo 51 mm), asociada a engrosamiento del intersticio interlobulillar adyacente y a algunas áreas parcheadas en vidrio esmerilado. Dicha lesión se extiende a través de la cisura menor hacia el LSD y hacia el hilio, donde amputa los bronquios segmentarios del LM y las ramas de la arteria pulmonar para dicho lóbulo, condicionando atelectasia completa hacia distal, además de producir leve retracción de la pleura parietal, con líquido laminar adyacente. En el resto del parénquima pulmonar presenta moderado enfisema centrolobulillar y paraseptal, sin otros nódulos sospechosos. No hay presencia de derrame pleural. Linfoadenopatía hiliar derecha de 10 mm. Adenopatía subcarinal de 13 mm. Linfonodos subaórtico y paratraqueales derechos de hasta 7 mm. Grandes vasos mediastínicos de calibre y trayecto conservado. Corazón de tamaño normal. Estructuras óseas visibles sin alteraciones traumáticas ni destructivas.

IMPRESIÓN DIAGNÓSTICA:
Masa pulmonar de lóbulo medio y lóbulo superior derecho neoplásica, de leve mayor tamaño que en examen previo, con signos de infiltración linfática carcinomatosa y adenopatías hiliares ipsilaterales y mediastínicas. Moderado enfisema pulmonar.